Hallazgos: Examen técnicamente adecuado, con buena opacificación de la arteria pulmonar y sus ramas. No se observan defectos de llene en el árbol arterial pulmonar compatibles con trombos. Tronco de la arteria pulmonar de 26 mm de diámetro. Cámaras cardiacas de tamaño conservado, con relación VD/VI < 1. Ateromatosis mixta aórtica y en el tercio proximal del tronco braquiocefálico y de la subclavia izquierda. No se observan linfonodos mediastínicos aumentados de tamaño. No se observa derrame pleural ni pericárdico. Árbol traqueo-bronquial principal permeable. Pulmones adecuadamente insuflados, sin imágenes de condensación ni nódulos mayores a 6 mm. Bandas atelectásicas subsegmentarias bilaterales. Esqueleto torácico con cambios degenerativos. Endoprótesis que comunica esófago con intestino delgado con moderada cantidad de contenido alimentario. Incidentalmente se observa litiasis renal izquierda de 7 mm, no obstructiva.
Impresión diagnóstica: Examen negativo para TEP. Ateromatosis mixta aórtica, de tronco braquiocefálico y subclavia izquierda.